INFORME DE TC DE TÓRAX
HALLAZGOS: Árbol traqueo bronquial principal permeable, con un tubo endotraqueal a 21 mm de la carina. Pulmones hipoinsuflados, con foco de condensación atelectasia completa del lóbulo inferior derecho. Opacidades en vidrio esmerilado de distribución en parche, algunas periféricas y otras centrales. Derrame pleural bilateral, moderado a derecha y leve a izquierda. Leve derrame pericárdico. Cavidades cardiacas aumentadas de tamaño. Calcificaciones coronarias. Grandes vasos mediastínicos de trayecto y calibre normales. Tronco de la arteria pulmonar mide 27 mm, la aorta ascendente 33 y aorta descendente 24 mm. Ateromatosis cálcica en aorta descendente.l Catéter venoso yugular derecho con extremo distal en vena cava superior y un catéter yugular izquierdo con extremo distal en tronco venoso braquiocefálico izquierdo, el cual presenta un tenue defecto de llene en la punta. No se observa linfonodos mediastínicos ni hiliares mayores a 10 mm. Sonda enteral con extremo distal en cavidad gástrica. Cambios degenerativos multisegmentarios dorsales. Tiroides de tamaño conservado. Se identifica una imagen hipodensa de 5 mm en lóbulo tiroideo izquierdo. Secuelas de fracturas costales anteriores derechos.
IMPRESIÓN DIAGNÓSTICA: Condensación y atelectasia del lóbulo inferior derecho. Opacidades parenquimatosas en vidrio esmerilado que pueden ser de origen inflamatorio - infeccioso. Derrame pleural bilateral mayor a derecha. Derrame pericárdico de leve cuantía. Cardiomegalia. Defecto de llene en vena innominada izquierda que podría corresponder a un trombo. Ateromatosis aortocoronaria.